Tomografía computada de tórax

Descripción de hallazgos:
Nódulo de 5 mm de diámetro en el segmento anterior del lóbulo superior derecho. Nódulo de 5 mm de diámetro en el segmento medial del lóbulo medio. Nódulo de 13,6 mm de diámetro en el segmento basal medial del lóbulo inferior derecho. Nódulo de 4 mm de diámetro en el segmento basal medial del lóbulo inferior derecho. Nódulo de 6,5 mm de diámetro en el segmento basal medial del lóbulo inferior derecho. Nódulo de 7,5 mm de diámetro en el segmento basal posterior del lóbulo inferior derecho. Opacidades periféricas y paramediastínicas en el lóbulo superior izquierdo, posiblemente secuelas de neumonitis actínica. Banda atelectásica en el segmento superior del lóbulo inferior izquierdo. En la séptima vértebra dorsal se observa una lesión esclerótica de margen irregular que interrumpe la cortical y compromete parcialmente el pedículo. En otras vértebras dorsales se observa algunas imágenes nodulares escleróticas, la mayor de ellas de aproximadamente 12 mm de diámetro en el cuerpo vertebral de L2. El cuerpo vertebral T10 se observa globalmente comprometido por lesiones liticas y blásticas. Las estructuras vasculares mediastínicas no presentan alteraciones, salvo algunas placas calcificadas en las paredes aórticas. Cámaras cardíacas de tamaño normal. Calcificaciones en arterias coronarias. No se observa derrame pleural.

Impresión diagnóstica:
Nódulos pulmonares bilaterales compatibles con metástasis. Lesiones líticas y blásticas en cuerpos vertebrales compatibles con metástasis.